Informe de TC de tórax
Descripción de hallazgos: Estudio con artefacto de movimiento que limita la interpretación. Árbol traqueobronquial principal permeable. Pulmones hipoinsuflados con algunos focos de vía esmerilado en el segmento superior del lóbulo inferior derecho, posiblemente por hipoventilación.. Moderada - Severa cuantía del derrame pleural derecho, que determina atelectasia pasiva de los segmentos basales del lóbulo inferior derecho. No se identifica neumotórax. Corazón de tamaño normal. Dilatación de la unión de mide hasta 40 mm. Estructura sacular con contenido aéreo en el mediastino, que impresiona corresponder a divertículo esofágico distal en tomografía previa, sin cambios. No se observan linfonodos aumentados de tamaño. No se identifican lesiones de carácter agresivo en el esqueleto torácico. Leve espondilosis dorsal. Gran hernia hiatal, con ascenso del fondo y parte del cuerpo gástrico, sin cambios.
Impresión: Moderado - Severo derrame pleural derecho, de mayor cuantía respecto a estudio previo. Resto del examen sin cambios.